TOMOGRAFÍA COMPUTADA DE TÓRAX

HALLAZGOS:
Nódulo de 6 mm de diámetro en el segmento posterior del lóbulo superior derecho sin variaciones. No se observan focos de condensación ni signos de enfermedad intersticial. No se observa derrame pleural. Grandes vasos mediastínicos de configuración y calibre conservado. Corazón de tamaño normal. No se observan adenopatías hiliares ni mediastínicas. Catéter de quimioterapia con su extremo distal en vena cava superior.

IMPRESIÓN DIAGNÓSTICA:
Nódulo pulmonar de naturaleza indeterminada en el lóbulo superior derecho, sin cambios con respecto a examenes previos.